Tomografía computada de tórax
Hallazgos: Vía aérea principal permeable. Mínima dilatación bronquial bilateral. Pulmones sin imágenes de condensación ni nódulos sospechosos. Tenue retículo periférico basal, de predominio izquierdo, similar a estudio previo. Corazón de tamaño normal. Grandes vasos mediastínicos de calibre y trayecto conservado. Ateromatosis aórtica. El tronco de la arteria pulmonar es de calibre normal, mide 24 mm. No se observa linfonodos mediastínicos aumentados de tamaño. Esófago de calibre conservado. Muy pequeña hernia hiatal por deslizamiento. Esqueleto torácico sin lesiones traumáticas ni infiltrativas. Pequeñas imágenes hipodensas hepáticas de aspecto quístico.
Impresión: Signos de enfermedad pulmonar difusa leve, estable. Ateromatosis aórtica. Pequeña hernia hiatal.